Informe de TC de tórax
Hallazgos: Vía aérea central permeable. No se identifican focos de condensación ni nódulos de aspecto sospechoso. Resolución prácticamente completa de las opacidades en vidrio esmerilado del pulmón derecho. Pequeño quiste aéreo de 6 mm basal derecho, sin cambios. Superficies pleurales sin alteraciones. Grandes vasos mediastínicos de calibre normal, con pequeñas calcificaciones en el arco. Como variante anatómica la arteria carótida común izquierda nace del tronco arterioso braquiocefálico. Corazón de tamaño normal. No se observa derrame pericárdico. Calcificaciones coronarias. No se identifican adenopatías mediastínicas, hiliares ni axilares. No se observa lesiones óseas destructivas.
Impresión: Examen sin evidencia de diseminación de primario conocido. Resolución prácticamente completa de los focos de vidrio esmerilado pulmonares derechos de aspecto inflamatorio - infeccioso descritos en estudio previo.